HALLAZGOS: Pulmones poco insuflados, banda de atelectasia subsegmentaria en lóbulo inferior derecho y lóbulo medio. Trazas de enfisema. No se demostró nódulos pulmonares sospechosos. Aorta y arteria pulmonar de calibre en límites normales. No hay adenopatías hiliares o mediastínicas. En la región cervicotorácica se visualiza una masa infiltrativa que compromete el lóbulo tiroideo izquierdo y el esófago cervical, desplazando la tráquea hacia anterior, sin disminuir significativamente su calibre, asociado a adenopatías regionales. Vena cava superior y troncos venosos permeables. No se demostró lesión ósea destructiva. No hay derrame ni engrosamiento pleural o pericárdico.
IMPRESIÓN: Masa infiltrativa en la región cervicotorácica con adenopatías regionales. No se demostró diseminación a distancia torácica.